Hallazgos:
Corazón de cuatro cámaras, de tamaño normal. En el vestíbulo de la aurícula izquierda, dependiendo del tabique interauricular y en íntima relación a la valva anterior de la mitral, se identifica una masa de forma lobulada, de bordes bien delimitados, de discreto realce al contraste, que no infiltra tejido vecinos y que mide 36 x 25 x 31 mm en sus ejes transverso, anteroposterior y longitudinal respectivamente. Leve engrosamiento de la valva anterior de la mitral. Pericardio sin alteraciones. Grandes vasos mediastínicos de trayecto y calibre normales. El tronco de la arteria pulmonar mide 25 mm. Placas de ateroma calcificadas en aorta, ramas supraaórticas y arterias coronarias. Traquea y bronquios principales permeables. No se observa condensación ni nódulos. Superficies pleurales lisas. No se observan linfonodos mediastínicos aumentados de tamaño. Esqueleto torácico sin lesiones. Alambres de sutura indemnes y continuos. Múltiples lesiones hepáticas hipodensas de aspecto quístico. Quiste simples en el tercio medio del riñón izquierdo de 64 mm.

Impresión diagnóstica:
Masa sólida en la aurícula izquierda, compatible con mixoma auricular. Ateroesclerosis aórtocoronaria. Quistes simples hepáticos. Quiste simples renal izquierdo.